TC de tórax

Hallazgos:
Examen técnicamente adecuado, con buena opacificación de la arteria pulmonar y sus ramas. No se observan defectos de llene en el árbol arterial pulmonar compatibles con trombos. Tronco de la arteria pulmonar de 26 mm de diámetro. Cámaras cardiacas de tamaño aumentado. Engrosamiento difuso de pared ventricular izquierda, mide hasta 10 mm. Grandes vasos mediastínicos sin alteraciones. No se observan linfonodos mediastínicos aumentados de tamaño. Derrame pleural bilateral, de mayor cuantía a derecha, asociado a atelectasias pasivas basales izquierdas.. Árbol traqueo-bronquial principal permeable. Pulmones sin imágenes de condensación ni nódulos. Focos de tenue vidrio esmerilado en los segmentos anterior y posterior del LSD y basal medial del LID. Esqueleto torácico sin lesiones traumáticas ni infiltrativas evidentes.

Impresión:
Examen sin evidencias de tromboembolismo pulmonar. Derrame pleural bilateral, de mayor cuantía a derecha, asociado a atelectasias pasivas izquierdas. Cardiomegalia. Focos de vidrio esmerilado en los lugares antes mencionados, de aspecto inespecífico.